Tomografía computada de tórax
Hallazgos: Árbol traqueo-bronquial principal permeable. Persiste engrosamiento bronquial difuso, con tapones mucosos subsegmentarios del lóbulo inferior derecho. No se observa imágenes de condensación. Cuatro nódulos pequeños menores de 3 mm bilaterales, calcificados, benignos, sin cambios. No se observa nódulos sospechosos. Han regresado las bandas atelectásicas basales izquierdas, persistiendo las del lóbulo medio y basales derechas. Disminución del número de estructuras vasculares del parénquima del lóbulo medio y lóbulo inferior derecho. Superficies pleurales y pericardio sin alteraciones. Corazón de tamaño normal. Calcificaciones de la válvula aórtica. Grandes vasos mediastínicos de trayecto y calibre normales. Finas placas de ateroma calcificadas en el arco aórtico. Han disminuido considerablemente en tamaño y número las adenopatías cervicales inferiores, axilares, mediastínicas e hiliares. En el presente control destaca una paratraqueal inferior derecha que mide actualmente 13 mm en su eje menor (previo 17mm) y otra retrotraqueal que mide 12 mm (previo 19 mm), las restantes se mantienen bajo 10 mm o han desaparecido. Pequeña hernia hiatal por deslizamiento. No se observa lesiones óseas destructivas. Imagen metálica en las partes blandas de la pared torácica lateral derecha.
Impresión: Importante disminución del compromiso adenopático. Algunos signos de bronquiolitis constrictiva del lóbulo medio y lóbulo inferior derecho. Pequeña hernia hiatal. Resto del estudio sin cambios significativos.